TC de tórax

Hallazgos:
Se logra adecuado contraste a nivel de arteria pulmonar y ramas segmentarias. No se observan defectos de llene sugerentes de trombos. Arteria pulmonar a nivel de la bifurcación de calibre aumentado, mide 33 mm. Cámaras cardiacas de tamaño aumentado en forma global. Árbol tráqueo-bronquial principal permeable. Grandes vasos mediastínicos de trayecto y calibre normal. Pulmones bien insuflados, sin imágenes de condensación. Opacidades parcheadas en vidrio esmerilado, bilaterales Leve derrame pleural bilateral. Adenopatías en región prevascular de 12 mm y en región pretraqueal de 11mm

Impresión:
Examen negativo para tromboembolismo pulmonar. Cardiomegalia global. Opacidades parcheadas bilaterales, inespecíficas. Leve derrame pleural bilateral. Algunas adenopatías mediastínicas.